TC de tórax

Descripción de hallazgos:
Árbol traqueo-bronquial principal permeable. Tubo traqueal a 35 mm de la carina. Focos de condensación y atelectasia en los lóbulos superiores asociado a áreas en vidrio esmerilado parcheadas, peribroncovasculares, de distribución difusa bilateral. Escaso derrame pleural bilateral. Corazón de tamaño normal. Grandes vasos mediastínicos de trayecto y calibre normales. No se observa linfonodos mediastínicos mayores de 10 mm. Linfonodos hiliares de hasta 9 mm. Esqueleto torácico sin lesiones traumáticas ni infiltrativas evidentes. Dos catéteres venosos yugulares derechos con extremo distal en vena cava superior y un catéter yugular izquierdo con extremo distal en vena innominada. Sonda enteral con extremo distal en estómago. Aumento de densidad del tejido adiposo subcutáneo del tórax anterior en línea media, compatible con edema.

Impresión:
Focos de condensación y extenso en vidrio esmerilado bilateral, compatible con diagnóstico de referencia. Escaso derrame pleural bilateral.